TC de tórax
Antecedentes: Tabaquismo crónico.
Hallazgos: Vía aérea principal permeables. No se observan imágenes de condensación. Nódulo pulmonar sólido de 5 mm y 4 mm en el segmento basal lateral del lóbulo inferior derecho (imagen 174), no presentes en examen del 2010. Pequeños nodulos de 3 mm en segmento anterior del lóbulo superior derecho (imágenes 96) sin cambios con respecto a examen previo. Linfonodo intrapulmonar adyacente a la cisura mayor izquierda (imagen 113). Trazas de enfisema centrolobulillar de predominio los lóbulos superiores bilateral. Corazón de tamaño normal. Superficies pleurales sin alteraciones. Pericardio fino. Grandes vasos mediastínicos de calibre y trayecto normal. Tronco de la arteria pulmonar de 23 mm de diámetro. No se observan linfonodos mediastínicos aumentado de tamaño. Cuerpos vertebrales de T1 y T2 se encuentran fusionados. No se observan otras lesiones óseas traumáticas ni destructivas en el esqueleto torácico. En las porciones visibles del abdomen destaca cálculos renales calcificados derechos en más grande de 4 mm.
Impresión diagnóstica: Nódulos pulmonares sólidos del lóbulo inferior derecho indeterminados, se sugiere controlar en 6-12 meses. Leve enfisema centrolobulillar bilateral. Barra vertebral en T1-T2 Litiasis renal derecha.